TC DE TÓRAX

HALLAZGOS:
Vía aérea principal permeable. Pulmones con múltiples focos de vidrio esmerilado en todos los lóbulos, de predominio periférico, con áreas de condensación peribroncovasculares en el segmento superior del lóbulo inferior derecho. No se observan nódulos sospechosos. No se identifica derrame pleural ni pericárdico. Corazón de tamaño normal. Ateromatosis coronaria leve. Grandes vasos mediastínicos de calibre normal. No se aprecian adenopatías mediastínicas. Linfonodo subcarinal de 14 mm en su eje menor. Esqueleto torácico sin lesiones traumáticas ni destructivas. Incidentalmente se identifican clips quirúrgicos en el lecho vesicular.

IMPRESIÓN DIAGNÓSTICA:
Neumonía multifocal con patrón altamente sugerente de COVID-19. Leve ateromatosis coronaria.